TC DE TÓRAX

DESCRIPCIÓN DE HALLAZGOS:
Árbol tráqueo-bronquial principal permeable. Grandes vasos mediastínicos de trayecto y calibre normal. El tronco de la arteria pulmonar de 27 mm. Aorta ascendente mide 28 mm y aorta descendente de 22 mm. Focos de condensación con disminución de volumen en segmento anterior del LSD, lóbulo medio y segmentos superior y basal posterior del LID. Derrame pleural loculado derecho con espesor de hasta 2 cm. Bandas atelectasicas basales izquierdas. No se observa linfonodos mediastínicos aumentados de tamaño. Corazón de tamaño normal.

IMPRESIÓN:
Condensaciones multifocales a derecha, asociado a leve derrame pleural loculado ipsilateral.